DESCRIPCIÓN DE HALLAZGOS:
Examen limitado por artefacto de movimiento respiratorio. Pulmones hipoinsuflados, con marcado ascenso del diafragma, especialmente a izquierda, lo que determina menor calibre del bronquio para el lóbulo inferior izquierdo. Tráquea y bronquios fuentes permeables. No se identifica focos de condensación. Leve enfisema pulmonar paraseptal. Atelectasia parcial de los lóbulos inferiores. Derrame pleural leve bilateral, algo mayor la izquierda. Grandes vasos mediastínicos de calibre normal. Ateromatosis cálcica de la aorta. Corazón de tamaño normal. No se observa adenopatías. Esqueleto torácico sin lesiones destructivas. Aplanamiento de los cuerpos vertebrales T7 y T10, compatible con fractura por insuficiencia; el cuerpo vertebral T7 está esclerótico y presenta leve desplazamiento del muro posterior vertebral. Deformidad de la caja torácica, dada por acentuada incurvación escoliótica en columna dorsolumbar de convexidad izquierda.

IMPRESIÓN:
Acentuado ascenso diafragmático, mayor a izquierda, con compresión del bronquio lobar inferior izquierdo. Enfisema pulmonar. Derrame pleural bilateral leve. Ateromatosis aórtica y coronaria. Fracturas por insuficiencia vertebrales dorsales.